TOMOGRAFÍA COMPUTADA DE TÓRAX

HALLAZGOS:
Árbol tráqueo-bronquial principal permeable. Grandes vasos mediastínicos de trayecto y calibre normal. Pulmones bien insuflados. Importante enfisema centroacinar y paraseptal de predominio en segmentos superiores. Nodulo solido periferico de 2 mm en el segmento basal anteromedial. Pequeño nódulo calcificado en segmento basal lateral del LID, benigno. No se observa derrame pleural. No se observa linfonodos mediastínicos aumentados de tamaño. Corazón de tamaño normal. Esqueleto torácico sin lesiones.

IMPRESIÓN:
Importante enfisema centroacinar y paraseptal. Nódulo de naturaleza indeterminada en el lóbulo inferior izquierdo.